Informe de TC de tórax
Hallazgos: Árbol traqueo-bronquial principal permeable. Leve engrosamiento de la vía aérea, asociado a discreta dilatación bronquial Pulmones adecuadamente insuflados, sin imágenes de condensación ni nódulos sospechosos. Disminución focal de atenuación en la base del hemitórax derecho sugerente atrapamiento aéreo este nivel. Superficies pleurales y pericardio sin alteraciones. Corazón de tamaño normal. Calcificaciones coronarias, en el anillo mitral y en el plano valvular aórtico. Aorta y arteria pulmonar de calibre normal. Placas parietales calcificadas aorticas y de vasos supra-aorticos.. No se observa adenopatías mediastínicas ni hiliares. Esqueleto torácico sin lesiones traumáticas ni infiltrativas evidentes. Pequeña hernia diafragmática posterior derecha, con contenido adiposo. Tiroides aumentada de tamaño con nódulos bilaterales. Imagen cálcica de 4 mm en la mama derecha.
Impresión diagnóstica: Examen sin hallazgos sugerentes enfermedad linfoproliferativa. Calcificaciones aorto-coronarias, de vasos supra-aórticos, en el anillo mitral y en el plano valvular aórtico. Bocio multinodular.